TOMOGRAFÍA COMPUTADA DE TÓRAX
DESCRIPCIÓN DE HALLAZGOS: Árbol traqueo bronquial principal permeable. Algunas bronquiectasias cilíndricas en los lóbulos inferiores. No observo focos de condensación ni nódulos pulmonares de aspecto sospechoso. Opacidades nodulares en vidrio esmerilado centrolobulillares en el segmento posterior del lóbulo superior derecho. Tenue patrón de atenuación en mosaico pulmonar bilateral de predominio en lóbulos inferiores, con menor número de estructuras vasculares en el parénquima hipodenso. Superficie pleural y pericardio sin alteraciones. Corazón de tamaño normal. Calcificación del anillo mitral. Grandes vasos mediastínicos de trayecto y calibre normal. El tronco de la arteria pulmonar mide 27 mm. Ateromatosis aórtica. No observo linfonodos mediastínicos mayores a 10 mm. Esqueleto torácico sin lesiones destructivas. Espondilosis dorsal.
IMPRESIÓN: Estudio sin evidencia de diseminación torácica. Signos de bronquiolitis infecciosa del lóbulo superior derecho. Ateromatosis aórtica. Bronquiectasias bibasales. Tenue patrón de atenuación en mosaico pulmonar bilateral, pudiera estar en contexto de bronquiolitis constrictiva.